Informe de TC de tórax
Hallazgos: Examen técnicamente adecuado, con buena opacificación de la arteria pulmonar y sus ramas. No se observan defectos de llene en el árbol arterial pulmonar compatibles con trombos. Tronco de la arteria pulmonar de 21 mm de diámetro. Cámaras cardiacas de tamaño conservado, con relación VD/VI < 1. Grandes vasos mediastínicos sin alteraciones. No se observan linfonodos mediastínicos aumentados de tamaño. Superficies pleurales y pericardio sin alteraciones. Árbol traqueo-bronquial principal permeable. Tenues opacidades en vidrio esmerilado en ambas bases de predominio central. Nódulo pulmonar sólido de 6 mm en el segmento basal posterior del lóbulo inferior derecho (imagen 222). Esqueleto torácico sin lesiones. En los segmentos visibles del abdomen destaca cirrosis hepática, con signos de hipertensión portal caracterizados por esplenomegalia y multiples cortocircuitos porto-sistémicos.
Impresión diagnóstica: Examen sin evidencias de tromboembolismo pulmonar. Nódulo pulmonar sólido de aspecto indeterminado, se sugiere controlar. Opacidades en vidrio esmerilados bibasales, pueden corresponder a hipoventilación. Cirrosis hepática con signos de hipertensión portal, caracterizados por esplenomegalia y circulación colateral.